TC DE TÓRAX

DESCRIPCIÓN DE HALLAZGOS:
Árbol traqueobronquial principal permeable, con algunos fenómenos de impactación mucosa en vía aérea distal, principalmente en lóbulo medio. Leve engrosamiento difuso de las paredes bronquiales. No se observan imágenes de condensación. Aumento de tamaño de un nódulo sólido del segmento apical del lóbulo superior derecho, de 2 a 3 mm (imagen 106) y de otro de 3 a 4 mm del segmento basal anterior del lóbulo inferior derecho, los restantes nódulos pulmonares bilaterales conocidos muestran estabilidad en número y tamaño, el mayor en el segmento basal anteromedial del lóbulo inferior izquierdo, de 11 mm. Elementos de sutura en la base pulmonar derecha. Derrame pleural derecho laminar residual, sin cambios. Corazón de tamaño normal. No se identifica derrame pericárdico. Grandes vasos mediastínicos de calibre y trayecto normales. No se identifican linfonodos mediastínicos ni hiliares aumentados de tamaño. Esqueleto torácico sin lesiones de aspecto agresivo. Lesiones escleróticas vertebrales y escapular izquierda, sin cambios.

IMPRESIÓN DIAGNÓSTICA:
Estabilidad de los nódulos pulmonares sólidos bilaterales conocidos, salvo aumento de tamaño no significativo de dos nódulos pulmonares derechos.